Hallazgos: Examen con adecuada opacificación de la arteria pulmonar y sus ramas. No se observan defectos de llene en el árbol arterial pulmonar. El tronco de la arteria pulmonar mide 27 mm. Corazón de tamaño normal. La relación VD/VI es menor a 1. No se observa engrosamiento ni derrame pericárdico. Grandes vasos mediastínicos de trayecto y calibre normales. No se identifican adenopatías hiliares ni mediastínicas. Árbol traqueo-bronquial principal permeable. No se observan focos de condensación. Tampoco se identifican nódulos de aspecto sospechoso. Escasas imágenes de enfisema centrolobulillar. Tenues densidades centrolobulillares en el lóbulo superior derecho. No se observa engrosamiento ni derrame pleural. Tampoco hay evidencia de neumotórax. Esqueleto o torácico sin evidencia de lesión ósea traumática ni destructiva.
Impresión: Examen negativo para tromboembolismo pulmonar. Las opacidades centrolobulillares en el lóbulo superior derecho de 4 un cuadro inflamatorio infeccioso.